HALLAZGOS:
Árbol traqueo bronquial principal permeable. No se identifican focos de condensación. Nódulos pulmonares sólidos bilaterales, sin cambios significativos en número ni tamaño respecto a estudio previo, el de mayor tamaño se encuentra en el segmento anterior del LSD de 12 mm. Pequeñas imágenes aisladas de enfisema centrolobulillar, sin cambios. No se observa derrame pleural. Pericardio sin alteraciones. Corazón de tamaño normal. Ateromatosis de arterias coronarias. Grandes vasos mediastínicos de calibre y trayecto normales. Calcificaciones parietales aórticas y en los planos valvulares mitral y aórtico. Tiroides aumentada difusamente de tamaño, identificándose por lo menos cuatro lesiones nodulares bilaterales de hasta 10 mm, sin cambios. Engrosamiento parietal difuso del esófago, sin cambios respecto al estudio previo, con una prótesis en su interior, la que no ha presentado variaciones en su posición. Adenopatías mediastínicas paratraqueal inferior izquierda y periesofágicas de hasta 10 mm, sin cambios respecto al examen anterior. Fracturas costales bilaterales antiguas. No se observan lesiones óseas de aspecto agresivo.

IMPRESIÓN:
Examen sin cambios significativos respecto a estudio previo. INFORME PACIENTE PROTOCOLO SEGÚN RECIST V 1.1 LESIONES TARGET Nº Órgano Subsitio Medidas (mm) Previo (mm) 1 Pulmón LSI (Img 63) 4 4 2 Pulmón LSI (Img 75) 11 11 3 Mediastino Periesofágico (Img 124) 10 10 Sumatoria Total 25 25 LESIONES NO TARGET Nº Órgano Subsitio 1 Pulmón Bilateral Presente Ä LESIONES NUEVAS Nº Órgano Subsitio Medidas (mm) 1 NO